Hallazgos: Vía aérea principal permeable. Opacidades de relleno alveolar periféricas en el lóbulo inferior derecho. No se observa derrame pleural ni neumotórax. Grandes vasos mediastínicos de calibre normal, con algunas placas de ateroma parcialmente calcificadas parietales aórticas. Corazón levemente aumentado de tamaño. Linfonodos mediastínicos de tamaño normal. Marcapasos en pared torácica anterior izquierda con electrodos en aurícula y ventrículo derechos. Pequeña hernia diafragmática posterior bilateral con contenido adiposo.
Impresión: Opacidades de relleno alveolar pulmonares derechas, que pueden ser de origen inflamatorio- infeccioso. Leve cardiomegalia. Ateromatosis cálcica aórtica.